Tomografía computada de tórax

Hallazgos:
Vía aérea principal permeable. Tubo traqueal a 38 mm de la carina. Atelectasia completa de los lóbulos inferiores. Moderado derrame pleural bilateral, con densidad de agua y sin signos de organización. Grandes vasos mediastínicos permeables y de calibre conservado, con algunas placas de ateroma parcialmente calcificadas parietales aórticas. Corazón de tamaño normal. No se observa derrame pericárdico. Linfonodos mediastínicos normales. Linfonodos hiliares izquierdos calcificados. Sonda enteral avanzada a abdomen. Catéter yugular derecho con extremo distal en vena cava superior. Signos de edema de la pared torácica inferior a derecha, con una pequeña colección líquida subcutánea profunda en el hipocondrio derecho de 46 mm, parcialmente visualizada. No se observa lesiones óseas de carácter agresivo. Aumento de densidad de las partes blandas adyacentes a los vasos cervicales izquierdos, podría correponder a pequeño hematoma postpunción.

Impresión:
Moderado derrame pleural bilateral. Atelectasia de lóbulos inferiores. Ateromatosis aórtica.